Hallazgos:
Vía aérea principal permeable, algunas secreciones en la tráquea proximal. No se observa focos de condensación. Derrame pleural leve a derecha y moderado a izquierda, sin signos de loculación. Atelectasia parcial del lóbulo inferior izquierdo. Grandes vasos mediastínicos permeables y de calibre normal. Placas de ateroma calcificadas parietales aórticas. Corazón de tamaño normal, no se observa derrame pericárdico. Calcificaciones coronarias. Adenopatía diafragmática anterior derecha de 10 mm. Moderado aumento de volumen y densidad de las partes blandas de la región cervical anterior e inferior, con enfisema asociado adyacente a la vena yugular interna derecha. Catéter yugular izquierdo con extremo distal insinuado en vena intercostal superior izquierda. Leve disminución de altura del cuerpo vertebral T11. Ginecomastia bilateral.

Impresión:
Derrame pleural bilateral mayor a izquierda. Ateromatosis aórtica y coronaria. Hematoma y leve enfisema de las partes blandas en región cervical inferior. Catéter yugular izquierdo en posición anómala.